INFORME DE TC DE TÓRAX

HALLAZGOS:
Árbol traqueo-bronquial principal permeable. Pulmones adecuadamente insuflados. Tres nódulos en segmento apicoposterior del LSI; uno de 4 mm (Imagen 67) que no se encontraba en examen aterior; y otros 2 nodulos de 7 mm (Imagen 118) y de 4 mm (Imagen 108) que aumentaron de tamaño. Nódulo de 5 mm en segmento basal posterior del LID, que no se encontraba (imagen 292). Nódulo de 3 mm en segmento superior del LID (imagen 238) Algunos nódulos centrolobulillares en segmento posterior del LSD sugerentes de impactación mucosa de vía aérea periférica. Tenue opacidad periférica en vidrio esmerilado en lóbulo superior izquierdo, asociado a leve engrosamiento septal, menor que en examen anterior, compatible con cambios post actínicos. Corazón de tamaño normal. Grandes vasos mediastínicos de trayecto y calibre normales. No se observan linfonodos mediastínicos aumentados de tamaño. Cambios postquirúrgicos de mastectomía izquierda Han aparecido numerosas lesiones blásticas en cuerpos vertebrales, escápula, humero proximal y costillas .

IMPRESIÓN:
Control Ca de mama. Progresión de las lesiones secundarias pulmonares y óseas.